Informe de TC de tórax

Hallazgos:
Artefacto por movimiento respiratorio, que disminuye la calidad de imagen. Árbol traqueobronquial principal permeable. Atelectasia completa del lóbulo inferior izquierdo y parcial del lóbulo superior izquierdo. Derrame pleural severo izquierdo, con densidad de agua, sin signos de loculación. Pequeños focos de condensación periféricos en el segmento lateral del lóbulo medio y segmento superior del lóbulo inferior derecho. Opacidad nodular subpleural en el lóbulo medio, de 6 mm. Corazón de tamaño normal. Grandes vasos mediastínicos de trayecto y calibre conservados, el tronco de la arteria pulmonar mide 26mm. Adenopatías paracardiacas derechas de hasta 8 mm. Foco de enostosis en vertebra dorsal baja. No se observa lesiones de aspecto traumático ni sustitutivo. Signos de edema del tejido adiposo subcutáneo de la pared torácica.

Impresión:
Derrame pleural izquierdo severo, con atelectasia completa del LII y parcial del LSI. Focos de condensación en lóbulo medio y lóbulo inferior derecho. Adenopatías mediastínicas.